TC DE TÓRAX
DESCRIPCIÓN DE HALLAZGOS: Árbol traqueo bronquial permeable. Acúmulo de secreciones en traquea proximal. Nódulo de 2 mm en el segmento basal anteromedial del lobulo inferior izquierdo. No se observa derrame pleural ni pericárdico. No identifico linfonodos hiliares ni mediastínicos aumentados de tamaño. Corazón de tamaño normal. Esófago de calibre conservado. Grandes vasos mediastínicos normales., salvo algunas placas calcificadas en las paredes aorticas.
IMPRESIÓN DIAGNÓSTICA: Pequeño nódulo indeterminado en el lobulo inferior izquierdo.